Informe de TC de tórax

Hallazgos:
Vía aérea principal permeable. Engrosamiento difuso de las paredes bronquiales. Leve dilatación bronquial cilíndrica en lóbulo medio y lóbulos inferiores. Impactaciones mucosas de la vía aérea distal. No se observa focos de condensación. Algunas densidades centrolobulillares pequeñas en vidrio esmerilado en los segmentos anterior del lóbulo superior derecho y basales anterior y posterior del lóbulo inferior derecho. Pequeña estructura vascular intrapulmonar dilatada en segmento anterior del lóbulo superior izquierdo, inespecífica. No se observa derrame pleural. Grandes vasos mediastínicos con dilatación de la arteria pulmonar hasta 35 mm. Corazón de tamaño normal. Calcificaciones en arterias coronarias y anillo mitral. No se observa derrame pericárdico. No se identificaron adenopatías. Cambios quirúrgicos de gastrectomía en manga. Foco de adelgazamiento parenquimatoso renal derecho de aspecto cicatricial. Hígado aumentado de tamaño a expensas del lóbulo izquierdo, de bordes romos. Sin lesiones óseas de carácter agresivo.

Impresión diagnóstica:
Bronquiectasias bilaterales y signos de bronquiolitis a derecha. Dilatación de la arteria pulmonar. Ateromatosis coronaria.